INFORME DE TC DE TÓRAX
HALLAZGOS: Traquea y bronquios permeables, de calibre conservado. Leves cambios cicatriciales en el segmento apical del lóbulo superior derecho, asociado a bronquiectasias. Leve derrame pleural izquierdo con densidad en rango líquido, sin evidencia de engrosamiento pleural. Atelectasia pasiva en el lóbulo inferior adyacente al derrame. En la aorta ascendente se observa un hematoma intramural que se extiende desde la unión sino-tubular hasta el cayado aórtico a la altura del nacimiento de la subclavia izquierda. El máximo diámetro de la aorta es de 6.5 cm. en la región de la aorta ascendente distal se observan dos imágenes ulceradas, una de ellas de 14 mm y otra de 11 mm, con boca de comunicación ancha. No se observan signos de rotura aórtica, sin embargo en la región proximal la pared aórtica esta mal definida y hay leve cantidad de líquido en el pericardio. En la aorta descendente se observa leve engrosamiento. No puedo descartar un hematoma intramural a este nivel, dado que no cuento con cortes sin contraste. La aorta mide, a nivel del anillo valvular 22 mm, a nivel sinusal 36 mm, a nivel de la unión sinotubular 29 mm, en su segmento ascendente 65 mm, en el cayado 36 mm y en su segmento descendente 30 mm. Ateroesclerosis aórtica y coronaria. Vascularización pulmonar conservada. No se observan imágenes de trombos. Corazón de tamaño normal. Leve derrame pericárdico. Linfonodos hiliares y mediastínicos de tamaño normal. Pequeño nódulo tiroideo derecho de 3 mm. Aplastamiento de T5, T9 y T11.
IMPRESIÓN DIAGNÓSTICA: Hematoma intramural de aorta ascendente, sin evidencia de rotura actual, con úlceras penetrantes en la región distal de la aorta ascendente. Leve derrame pericárdico. Leve derrame pleural izquierdo y atelectasia pasiva pulmonar.